Hallazgos: Tráquea y bronquios principales permeables. Cánula de traqueostomía bien posicionada. Persiste compromiso pulmonar difuso caracterizado fundamentalmente por áreas de relleno alveolar en los lóbulos inferiores, que en el estudio previo correspondían a aumento de la densidad en vidrio esmerilado y persiste el compromiso difuso en vidrio esmerilado en los lóbulos superiores. Se acompaña de distorsión de la arquitectura pulmonar con áreas de retracción, agrupamiento de estructuras bronco-vasculares, algunas de las cuales tienen dilatación de su lumen. Hay un área de atrapamiento aéreo con escaso parénquima en los segmentos basales del lóbulo inferior izquierdo. Respecto de las adenopatías mediastínicas estas persisten pero han disminuido de tamaño a modo de ejemplo una adenopatía pre-vascular en el estudio previo medía 17 mm. y en el estudio actual mide 12 mm. en su diámetro menor. Edema generalizado del tejido adiposo subcutáneo y mediastínico. Sonda enteral por esófago torácico con extremo distal dirigido hacia el abdomen. Derrame pleural derecho de leve cuantía, pero mayor que en el estudio previo. Corazón aumentado de tamaño. No observo derrame pericárdico. Drenaje pleural derecho que ingresa por vía intercostal y tiene su extremo distal dirigido hacia ese vértice pulmonar.
Impresión: Compromiso pulmonar difuso con patrón predominante relleno alveolar generalizado, que ha aumentado respecto a estudio previo especialmente en los lóbulos inferiores. Derrame pleural derecho de mayor cuantía que en estudio previo. Leve disminución de tamaño de adenopatías mediastínicas.